Descripción de hallazgos:
Árbol tráqueo-bronquial principal permeable. Grandes vasos mediastínicos de trayecto y calibre normal. Pulmones bien insuflados, sin imágenes de condensación. Múltiples nódulos pulmonares sólidos, el nódulo del segmento basal anterior del LII ha disminuido de tamaño, mide, 2,6 mm, también han disminuido algunos nódulos del lóbulo medio e inferior derecho, el resto de los pequeños nódulos impresionan de similar tamaño. No se observa derrame pleural. No se observa linfonodos mediastínicos aumentados de tamaño. Corazón de tamaño normal. Placas de ateroma calcificadas a nivel aórtico. Nódulo tiroideo sólido-quístico en el lóbulo izquierdo de 28 x 23 mm.

Impresión:
Nódulos pulmonares de leve menor tamaño con respecto a examen previo. Ateromatosis aortica Nódulo tiroideo izquierdo sólido quístico.